Tomografía computada de tórax
Hallazgos: Árbol tráqueo-bronquial principal permeable. Pulmones bien insuflados, sin imágenes de condensación. Bandas atelectásicas en lingula y segmento basal anteromedial de LII, lóbulo medio. Múltiples nódulos pulmonares pequeños menores de 3 mm. No se observa derrame pleural. Grandes vasos mediastínicos de trayecto y calibre normal. Tronco de arteria pulmonar de 26 mm, escasas placas ateromatosas en aorta y coronarias. Corazón aumentado de tamaño a expensas principalmente del VI. Adenopatía de 1 cm en ventana aortopulmonar, adenopatía calcificada subcarinal, cervical derecha de 12 mm.
Impresión: Pequeños nódulos pulmonares menores de 3 mm, de origen indeterminado. Linfonodo cervical y mediastínico aumentados de tamaño. Atelectasias subsegmentarias en segmentos indicados. Cardiomegalia.